Tomografía computada de tórax
Descripción de hallazgos: Examen técnicamente adecuado, con buena opacificación de la arteria pulmonar y sus ramas. No se observa defectos de llene en el árbol arterial pulmonar compatibles con trombos. Tronco de la arteria pulmonar de 19 mm de diámetro. Aorta y vasos supraaórticos de calibre normal con ateromatosis. Dilatación de arteria bronquial derecha a 3 mm. Catéter venoso central de inserción periférica izquierdo en vena cava superior, insinuado en la desembocadura de la vena ácigos. Fragmento de catéter en vena innominada, con extremo distal en vena cava superior. Reflujo del medio contraste a través del sistema venoso ácigos. Cámaras cardiacas de tamaño conservado, con relación VD/VI < 1. No se observa derrame pericárdico, calcificaciones coronarias. Derrame pleural bilateral moderado, mayor a derecha, loculado a izquierda. Vía aérea central permeable con bronquiectasias cilíndricas en todos los lóbulos. Focos de condensación subpleurales en lóbulos superiores y lóbulo medio, de distribución anterior, asociados a dilatación bronquial y disminución de volumen. No se observa nódulos pulmonares. Sin lesiones óseas de aspecto agresivo. Secuela de fractura del tercer arco costal anterior derecho. Esófago cervical dilatado con contenido de retención. Calcificación de partes blandas en pared torácica derecha.
Impresión: Examen sin evidencias de tromboembolismo pulmonar. Cambios de aspecto secuelar actínico en lóbulos superiores. Derrame pleural bilateral moderado, con signos de loculación a izquierda. Bronquiectasias bilaterales. Ateromatosis aortocoronaria y de troncos supraaórticos. Fragmento de catéter en vena innominada.